Informe de TC de tórax
Descripción de hallazgos: Arbol traqueo-bronquial principal permeable. Pequeño nódulo calcificado en segmento superior de lóbulo inferior derecho, de aspecto benigno. No se observan focos de condensación ni nódulos sospechosos. No se observa derrame pleural ni pericáridico. Corazón de tamaño normal. Grandes vasos supraaórticos de configuración norma. No se observan linfonodos mediastínicos aumentados de tamaño. No se observan lesiones óseas traumáticas ni destructivas. Reservorio de quimioterapia en espesor de tejido subcutáneo de región pectoral derecha con extremo distal en vena cava superior. Pequeño nódulo hipodenso en lóbulo tiroideo izquierdo.
Impresión diagnóstica: Examen sin signos de diseminación torácica.